TC DE TÓRAX

DESCRIPCIÓN DE HALLAZGOS:
Arteria pulmonar de calibre normal, adecuadamente contrastada. No se observan defectos de llene sugerentes de tromboembolismo pulmonar. Aorta permeable, de calibre normal, sin imágenes sugerentes de disección o placas ulceradas. Corazón de tamaño normal. No se observa linfonodos mediastínicos aumentados de tamaño. Árbol tráqueo-bronquial principal permeable. Pulmones bien insuflados. Se observa patrón micronodular bilateral, que compromete especialmente a los lóbulos superiores, más marcado a nivel de los segmentos apical y posterior del lóbulo superior derecho. Hay disposición en árbol en brote y algunas imágenes de aspecto nodular, posiblemente por coalescencia, la mayor de 12mm, a derecha. En ambos ápices pulmonares existen bandas parenquimatosas de aspecto cicatricial, asociada a algunas dilataciones bronquiales. No se observa derrame pleural ni pericardico.

IMPRESIÓN:
Examen negativo para tromboembolismo pulmonar. Los hallazgos descritos en el parénquima pulmonar podrían corresponder a etiología infecciosa, considerar dentro de los diagnósticos diferenciales, TBC postprimaria.